HALLAZGOS: Árbo tráqueo-bronquial principal permeable. No se observa imágenes de condensación. Se identifican dos nódulos sólidos pulmonares pericisurales de 4 mm, uno ubicado en el segmento basal anterior del lóbulo inferior derecho (imagen 178) y otro en la cisura menor, ambos miden tiene forma poligonales con aspecto de linfonodos. Superficies pleurales y pericardio sin alteraciones. No se observa derrame pleural. Corazón de tamaño normal. Grandes vasos mediastínicos de trayecto y calibre normales. No se observa linfonodos mediastínicos aumentados de tamaño. Esqueleto torácico sin lesiones traumáticas ni infiltrativas evidentes.
IMPRESIÓN: Pequeños nodulos pulmonares con características de linfonodos intrapulmonares.